TC de tórax

Hallazgos:
Árbol traqueobronquial principal permeable. No se identifica focos de condensación ni nódulos. Bandas atelectásicas en el lóbulo medio y en la língula, sin cambios en comparación estudio. Superficies pleurales y pericardio sin alteraciones. Corazón de tamaño normal. Grandes vasos mediastínicos de calibre y trayecto conservado. No se identifica linfonodos mediastínicos aumentados de tamaño. Esqueleto torácico sin lesiones óseas traumáticas ni destructivas evidentes. Presencia de tejido tímico en mediastino anterior, posiblemente por hiperplasia.

Impresión diagnóstica:
Examen sin evidencia de metástasis de primario conocido.